Informe de TC de tórax
Hallazgos: Vía aérea central permeable. Parénquima pulmonar de volumen y arquitectura normales, no observo imagen de condensación o nódulos sospechosos. Superficies pleurales, pericardio sin alteraciones. Corazón y vasos mediastínicos de calibre y trayecto normal, no observo adenopatías mediastínicas.
Impresión: Sin evidencia de diseminación torácica.